HALLAZGOS: Neutropenia febril, anemia aplástica severa. Hallazgos. Vía aérea principal permeable. No se observa focos de condensación. Algunos nódulos pulmonares bilaterales periférico de predominio en los lóbulos superiores, el mayor de 6 mm en segmento basal anterior del inferior derecho. Bandas atelectásicas bibasales. Grandes vasos mediastínicos permeables y calibre normal. Algunas placas de ateroma calcificadas y no calcificadas parietales aórticas y el origen de la arteria subclavia izquierda. Corazón de tamaño normal. No se observa derrame pericárdico. Calcificación en los velos de la válvula aórtica. Sin evidencia de adenopatías. Líquido pleural laminar izquierda. Sin lesiones óseas de carácter agresivo.